TC de tórax

Antecedentes clínicos de carcinoma peritoneal primario en control. Se dispone de tomografía computada del 23 de mayo del 2018. Hallazgos. Tráquea y bronquios de calibre normal, permeables. Leve dilatación bronquial en los lóbulos inferiores. Bandas atelectásicas en lóbulos superior e inferior derechos. No se observa nódulos de carácter sospechoso. Rebordes pleurales lisos, no se observa derrame. Corazón de tamaño normal. Arteria pulmonar de calibre conservado. Aorta de calibre y trayecto normales. No se identifica adenopatías en mediastino ni axilares. No se identifica lesiones óseas destructivas.

Impresión diagnóstica:
Sin evidencia de diseminación secundaria. Escasas bronquiectasias cilíndricas bibasales.